TOMOGRAFÍA COMPUTADA DE TÓRAX
HALLAZGOS: Tráquea y bronquios principales permeables Aorta y vasos supraaórticos de calibre conservado y permeables Cavidades cardiacas de tamaño normal No se observa derrame pericardico Pulmones de adecuada transparencia, sin nódulos ni condensacions Fenomenos hipoventilatorios bibasales No se observa derrame pleural ni neumotórax En ventana ósea no se observa focos de fractura.
IMPRESIÓN: Examen sin hallazgos de significado patológico.